TC DE TÓRAX

HALLAZGOS:
Extenso derrame pleural izquierdo. Derrame pleural derecho de menor cuantía. No se observa masas ni nódulos pulmonares. A nivel de língula se observa una banda atelectásica subsegmentaria. Imágenes similares se observan en el lóbulo medio. En el segmento anterior de ambos lobulos superiores se observa sendas opacidades focales en vidrio esmerilado que pueden corresponder a focos infecciosos. Imagen aislada de enfisema en ambos lobulos superiores.. Árbol traqueo bronquial principal permeable. Placas calcificadas en las paredes aórticas.